TC DE TÓRAX
ANTECEDENTES CLÍNICOS: Dolor abdominal en estudio, en hipocondrio derecho, baja de peso. Neumonía versus síndrome bronquial obstructivo.
HALLAZGOS: Examen con artefacto de movimiento. Vía aérea principal permeable. Engrosamiento bronquial difuso bilateral, mayor hacia las bases. Opacidades nodulares apicales izquierdas y bandas parenquimatosas asociadas a bronquiectasias en língula, de aspecto cicatricial. Existen además otras bandas atelectásicas bilaterales, mayores en zonas medias y en base pulmonar. No se observa focos de condensación ni nódulos mayores de 6 mm. Superficies pleurales y pericardio sin alteraciones. Corazón de tamaño aumentado, con dilatación de ambas aurículas. Calcificaciones en vasos coronarios. Grandes vasos mediastínicos de calibre normal. Ateromatosis mixta aórtica y de vasos supraaórticos, con numerosas placas hipodensas de superficie irregular en aorta torácica. Engrosamiento parietal de aspecto nodular e irregular en esófago distal, de aproximadamente 13 mm extensión con un espesor de hasta 9 mm y que realza con el uso de contraste. Se asocia la presencia de pequeñas adenopatías periesofágicas y gástricas derechas de hasta 16 mm. Adenopatías paratraqueales inferiores bilaterales, hiliares izquierdas y subaórticas, algunas con centro hipodenso de hasta 12 mm. No se observan lesiones agresivas evidentes en el esqueleto torácico. Cambios degenerativos en columna dorsal y lesión hipodensa en cuerpo vertebral de T7, que puede corresponder a un hemangioma.
IMPRESIÓN: Engrosamiento parietal esofágico de aspecto neoplásico. Se sugiere estudiar dirigidamente con endoscopia. Adenopatías mediastínicas e hiliares izquierdas. Cardiomegalia, con dilatación biauricular. Ateromatosis aorto-coronaria, con numerosas placas irregulares en aorta torácica.